HALLAZGOS:
Tráquea y bronquios principales permeables.. Se observa un gran foco de condensación heterogéneo masiforme de bordes parcialmente delimitados, que compromete el lóbulo superior derecho, con áreas cavitadas e imágenes quísticas en su interior y en el parénquima, con zonas de menor captación de contraste de aspecto necrótico, contacta la pleura parietal y alcanza la región hiliar, retrae la cisura menor, mide aproximadamente 7,2 cm en su eje mayor en el plano axial, se asocia a engrosamiento bronquial pero no determina amputación de las estructuras broncovasculares adyacentes. Este foco impresiona estar presente en imágenes no dirigidas de RM cervical de abril de 2017. Resto del parénquima pulmonar impresiona conservado. No se observa otros focos de condensación o nódulos sospechosos. No hay presencia de derrame pleural. No se aprecia linfonodos mediastínicos aumentados de tamaño. Grandes vasos intratorácicos de trayecto y calibre normal. Corazón de tamaño conservado. No se identifica derrame pericárdico. Esqueleto visible sin lesiones agresivas. Cage intersomáticos en columna cervical inferior.

IMPRESIÓN DIAGNÓSTICA:
Condensación masiforme del LSD cavitada y abscedada, que puede ser de origen neoplásico.